Tomografía computada de tórax

Antecedentes:
Neoplasia testicular. Control Comparación. Tomografía del 5 de febrero de 2019

Descripción de hallazgos:
Tráquea y bronquios permeables. Parénquima: sin focos de condensación ni nódulos sospechosos. Pleura normal. Aorta de trayecto y calibre normal. Arteria pulmonar de calibre conservado. Corazón normal. Linfonodos mediastínicos e hiliares de tamaño normal. Esófago sin lesiones. Estructura ósea: foco de enostosis costal izquierdo. Pared torácica sin hallazgos.

Impresión diagnóstica:
Sin evidencia de diseminación torácica.